INFORME DE TC DE TÓRAX

DESCRIPCIÓN DE HALLAZGOS:
Artefacto de movimiento respiratorio que degrada la calidad de la imagen. Adecuado contraste de arteria pulmonar y ramas principales. Defectos de llene arteriales pulmonares que comprometen la rama interlobar derecha, rama para el lóbulo medio y ramas segmentarias del lóbulo medio, basales inferiores derechas, en lóbulo superior izquierdo y subsegmentarias en el lóbulo superior derecho, lóbulo medio y lóbulo superior izquierdo compatibles con trombos. Tronco de la arteria pulmonar de calibre conservado, mide 24 mm. Corazón con una relación VD - VI menor de 1, sin desviación septal. Aorta torácica de calibre conservado. Linfonodos mediastínicos de tamaño normal. Vía aérea principal permeable. No se observa focos de condensación ni derrame pleural.

IMPRESIÓN DIAGNÓSTICA:
Tromboembolismo pulmonar lobar derecho, segmentario y subsegmentario bilateral de aspecto agudo, sin signos de sobrecarga ventricular.